INFORME DE TC DE TÓRAX

HALLAZGOS:
Árbol tráqueo-bronquial principal permeable. Leve engrosamiento bronquial y algunas impactaciones mucosas periféricas. Pequeños nódulos pulmonares derechos, los mayores son de 4 mm en LSD (imágenes 63, 179), otros de 2mm en LID (imagen 238 y 271), calcificados y sin cambios al comparar con estudio previo del año 2014 Pleura sin alteraciones. Corazón de tamaño normal. Pericardio sin alteraciones. Grandes vasos mediastínicos de trayecto y calibre normal. Aneurisma sacular de la pared izquierda del arco aórtico a la altura el nacimiento de la arteria subclavia izquierda, con diámetro máximo de 36 mm, sin cambios significativos. Calcificaciones en arco aórtico y aorta descendente. Calcificaciones en el territorio coronaria izquierdo. Lesión hipodensa tiroidea izquierda de 7 mm. No se observa linfonodos mediastínicos aumentados de tamaño. Esqueleto sin lesiones infiltrativas.

IMPRESIÓN:
Pequeños nódulos pulmonares benignos Aneurisma sacular del arco aórtico. Ateromatosis aórtica y coronaria.